Tomografía computada de tórax
Hallazgos: Árbol traqueo bronquial principal permeable. Pulmones adecuadamente insuflados, no se observan imágenes de condensación . Nódulo de 4 mm en LII (imagen 129). Superficies pleurales y pericardio sin alteraciones. Corazón de tamaño normal. Grandes vasos mediastínicos de trayecto y calibre conservado. Catéter venoso yugular derecho, con su extremo distal en la aurícula derecha y reservorio en el tejido supra subcutáneo anterior al músculo pectoral mayor. No se demostró adenopatías mediastínicas, linfonodo paratraqueal inferior derecho de 7 mm. Esqueleto torácico sin lesiones óseas traumáticas ni infiltrativas evidentes.
Impresión diagnóstica: Nódulo pulmonar indeterminado.